Informe de TC de tórax

Hallazgos:
Aorta torácica y troncos supraaórticos permeables, de calibre y trayecto conservados. No se observan signos de sangrado activo en el tórax, tampoco dilatación de las arterias bronquiales. Tronco de la arteria pulmonar de calibre normal, mide 25 mm de diámetro. No se identifican trombos en sus ramas principales. Corazón de tamaño normal, no se observa derrame pericárdico. Linfonodos mediastínicos de tamaño normal. Superficies pleurales sin alteraciones. Árbol traqueo-bronquial principal permeable. Pulmones sin imágenes de condensación ni nódulos sospechosos. Resolución de los focos de relleno alveolar visualizados en el segmento apical y anterior del LSD y de los focos de vidrio esmerilado del segmento posterior del LSD y del lóbulo medio, persistiendo algunas opacidades en vidrio esmerilado en los segmentos apical y anterior del LSD. Quiste pulmonar aéreo de pared fina de 7 mm, ubicado en el segmento apical del LSD, sin cambios. Esqueleto torácico sin lesiones traumáticas ni infiltrativas evidentes. Disminución difusa de la densidad hepática, compatible con esteatosis. Pequeña lesión focal hepática en el segmento VII hipervascular compatible con hemangioma, mide 5 mm. Nefrolitiasis izquierda de 3 mm, no obstructiva.

Impresión:
Disminución de la densidad y extensión de opacidades pulmonares derechas.